Hallazgos:
Árbol traqueo-bronquial principales permeables. No se observa imágenes de condensación Pequeñas atelectasias basales bilaterales y atelectasia subsegmentaria en el lóbulo inferior izquierdo Nódulo de 2 mm en el segmento lateral del lóbulo medio (imagen 95), ya descritos en el examen previo, sin cambios. No se observan nódulo pulmonares mayores a 4 mm. Silueta cardiaca de tamaño normal, pericardio fino. La aorta ascendente mide hasta 43 mm en el plano axial. Placa calcificadas en aorta, coronarias y en los planos válvulares aórtico y mitral Variantes anatomicas de arteria subclavia derecha aberrante (de curso retro esofágico) y vertebral izquierda con origen independiente del arco aórtico. Tronco de la arteria pulmonar mide 25 mm en el plano axial. Persiste significativa disminución de calibre de la vena subclavia, yugular interna izquierdas y vena innominada No se observa linfonodos mediastinicos aumentados de tamaño. Multiples puentes oseos interventebrales sin disminución de la altura de los cuerpos vertebrales. Sin lesiones óseas destructivas evidentes

Impresión:
Pequeño nódulo pulmonar indeterminado, estable. Dilatación de la aorta ascendente. Ateromatosis aorto-coronaria.